Informe de TC de tórax

Hallazgos:
Árbol traqueo-bronquial principal permeable. Pulmones adecuadamente insuflados. Múltiples focos parcheados de opacidades en vidrio esmerilado y de condensaciones que comprometen todos los segmentos pulmonares, de predominio bibasal. Superficies pleurales y pericardio sin alteraciones. Corazón de tamaño normal. Grandes vasos mediastínicos de trayecto y calibre normales. Finas calcificaciones del arco aórtico. Discreto aumento de tamaño de linfonodos subcarinales Esqueleto torácico sin lesiones infiltrativas ni traumáticas.

Impresión diagnóstica:
Hallazgos tomográficos de neumonía multifocal con patrón típico COVID-19.